Tomografía computada de tórax
Hallazgos: Árbol traqueo-bronquial principal permeable. Extensas opacidades en vidrio esmerilado, difusas y bilaterales, que tienden a confluir conformando incipientes focos de condensación en el segmento posterior del lóbulo superior derecho y apicoposterior del lóbulo superior izquierdo en menor medida. Imágenes nodulares bilaterales, de hasta 11 mm en el segmento posterior del lóbulo inferior izquierdo. Superficies pleurales y pericardio sin alteraciones. Corazón de tamaño normal. Grandes vasos mediastínicos de trayecto y calibre normales. Algunas placas de ateroma calcificadas en aorta descendente. Linfonodos mediastínicos aumentadoa de tamaño paratraqueal superior e inferior de hasta 14 mm. Esqueleto torácico sin lesiones traumáticas ni infiltrativas evidentes. Se observan algunos nódulos tiroideos bilaterales de hasta 12 mm a derecha.
Impresión: Extensas opacidades en vidrio esmerilado difusas e incipientes focos de condensación en ambos lóbulos superiores, inespecíficos. Considerar dentro de los diagnósticos diferenciales, origen inflamatorio- infeccioso, germen oportunista o hemorragia alveolar. Adenopatías mediastinicas. Nódulos pulmonares bilaterales. Controlar Leve ateromatosis aórtica. Nódulos tiroideos bilaterales.